Informe de TC de tórax

Descripción de hallazgos:
Se logra adecuado contraste a nivel de arteria pulmonar y ramas segmentarias. Moderado artefacto de movimiento respiratorio. No se observan defectos de llene sugerentes de trombos. Arteria pulmonar a nivel de la bifurcación de calibre normal. Cámaras cardiacas de tamaño normal, sin desviación de septo y con relación VD/VI menor a 1. Árbol tráqueo-bronquial principal permeable. Grandes vasos mediastínicos de trayecto y calibre normal. Pulmones poco insuflados, se observan focos parcheados de densidad en vidrio esmerilado, de predominio en segmento anterior del LSD y anteromedial del LII. Atelectasias subsegmentarias bibasales. Signos de edema del intersticio axial. Derrame pleural bilateral de leve a moderada cuantía, mayor a izquierda. Leve derrame pericárdico. Linfonodos mediastínicos menores de 10 mm. Se observa escasa cantidad de líquido libre periesplénico.

Impresión diagnóstica:
Examen negativo para tromboembolismo pulmonar. Opacidades pulmonares en vidrio esmerilado, probablemente de origen infeccioso. Moderado derrame pleural bilateral y leve ascitis. Leve derrame pericárdico.